Informe de TC de tórax
Descripción de hallazgos: Árbol traqueo-bronquial principal permeable. Pulmones adecuadamente insuflados, sin imágenes de condensación ni nódulos sospechosos. Nódulo sólido subpleural de 3 mm en el segmento superior del LII (imagen 116), con características de posible linfonodo. Superficies pleurales y pericardio sin alteraciones. Corazón de tamaño normal. Tronco de la arteria pulmonar dilatada hasta 32 mm. Resto de los grandes vasos mediastínicos de trayecto y calibre normales. Placas de ateroma parcialmente calcificadas en arco aórtico, aorta descendente y troncos supraórticos. Arteria bronquial como común tronco común desde la subclavia izquierda, a 12 mm de su nacimiento se presenta aneurisma sacular con calcificaciones periféricas, que mide 21 x 13 mm. Hacia distal se observa dilatada y permeable, así como sus ramas. Pequeña hernia hiatal. Esqueleto torácico sin lesiones.
Impresión diagnóstica: Sin evidencia de diseminación torácica. Signos de hipertensión pulmonar. Dilatación de arterias bronquiales, aneurisma sacular del tronco arterial bronquial.